Informe de TC de tórax

Hallazgos:
Arbol traqueobronquial principal permeable. Estructuras vasculares mediastínicas de calibre y trayecto normales. No se observa linfonodos mediastínicos aumentados de tamaño. Cámaras cardiacas de tamaño dentro de rangos normales. Pulmones bien insuflados. No se observo nódulos ni focos de condensación pulmonar.

Impresión:
Examen sin hallazgos patológicos significativos.